TC de tórax

Hallazgos:
Árbol traqueobronquial el principal permeable. Bronquiectasias cilíndricas y quísticas en la língula, y en menor medida, en el lóbulo superior derecho. Dilataciones bronquiolares focales aisladas en el lóbulo inferior derecho. Persiste el foco de condensación que compromete el lóbulo superior derecho, sin variación. Los focos en vidrio esmerilado en el lóbulo superior izquierdo y en la periferia del segmento apical del lóbulo superior derecho han disminuido levemente. Leve enfisema paraseptal y centrolobulillar en lóbulos superiores. Superficies pleurales y pericardio sin alteraciones. Corazón de tamaño normal. Grandes vasos mediastínicos de trayecto y calibre normales. Ateromatosis cálcica aórtica y de arterias coronarias, con compromiso de la raíz aórtica y aorta ascendente proximal. Linfonodos mediastínicos e hiliar derecho sin cambios. Esqueleto torácico sin lesiones traumáticas ni destructivas.

Impresión:
Neumonía bilateral, con foco en lóbulo superior derecho sin cambios y discreta disminución del vidrio esmerilado del lóbulo superior izquierdo. Resto del examen sin variación.